Tomografía computada de tórax
Descripción de hallazgos: Masa de bordes espiculados en el lóbulo superior derecho adyacente a la cisura menor, rodeada de área en vidrio esmerilado y retículo, sin cambios significativos al comparar con examen previo, en sus ejes mayores mide 7.4 x 5.2 cm en el corte axial a nivel del cayado de la vena ácigos. Nódulo de 25 mm en el segmento superior del lóbulo inferior izquierdo e imagen nodular aplanada en el segmento ápico posterior del lóbulo superior izquierdo, de 2 cm., ambas sin cambios al comparar con examen previo. Nódulo de 16 mm en el segmento superior del lobulo inferior derecho, con calcificaciones puntiformes en su espesor, sin variaciones. Adenopatía paratraqueal derecha de 15 mm de diámetro mayor sin variaciones. No se observan otras adenopatías mediastínicas. No se observa derrame pleural ni pericárdico. Aorta y arteria pulmonar permeables. Ateromatosis cálcica aórtica. Corazón de tamaño normal.
Impresión: Control de Ca pulmonar, sin variaciones significativas al comparar con examen previo.